TOMOGRAFÍA COMPUTADA DE TÓRAX

HALLAZGOS:
Vía aérea principal permeable. No se observan focos de condensación ni nódulos pulmonares sospechosos. Nódulo calcificado benigno de 11 mm en lóbulo superior derecho, sin cambios. Fina banda atelectásicas basales posteriores. Superficie pleural y pericardio sin alteraciones. Corazón de tamaño normal. Tenue calcificación del plano valvular aórtico. Grandes vasos mediastínicos de calibre y trayecto normal. Calcificaciones parietales de la aorta y en arteria subclavia izquierda. No se observan linfonodos mediastínicos aumentados de tamaño. Esqueleto torácico sin lesiones traumáticas ni destructivas. Cambios degenerativos de la columna dorsal. Reservorio de quimioterapia en plano subcutáneo de la región pectoral derecha, con extremo distal del catéter en vena cava superior. Pequeño nódulo tiroideo izquierdo de 3 mm.

IMPRESIÓN:
Estudio sin evidencias de diseminación del primario conocido. Ateromatosis aórtica y de vasos supraaórticos. Nódulo tiroideo izquierdo.